Tomografía computada de tórax
Hallazgos: Árbol tráqueo-bronquial principal permeable. No se identifican focos de condensación ni derrame pleural. Cambios postquirúrgicos en el pulmón derecho caracterizado por algunas bandas parenquimatosas densas, sin cambios. Disminución de tamaño del nódulo pulmonar sólido en el segmento basal posterior derecho (imagen 92), medía 11 mm y actualmente mide 7 mm. Superficies pleurales y pericardio sin alteraciones. Corazón de tamaño normal. No se identifican linfonodos mediastínicos aumentados de tamaño. Fractura antigua en el séptimo arco costal posterior derecho. Reservorio de quimioterapia pectoral derecho, con su extremo distal en vena cava superior.
Impresión: Nódulo pulmonar basal derecho de menor tamaño que en examen previo. Cambios quirúrgicos derechos.